TC DE TÓRAX
DESCRIPCIÓN DE HALLAZGOS: Válvula aórtica: De morfología bicúspide, presenta rafes severamente calcificados (2) , apertura excéntrica severamente limitada, hay calcificación severa de los velos, las comisuras y calcificación moderada del anillo con zonas de calcio protruyente de hasta 4 mm. medición anillo valvular aórtico: diámetros: 29,8 x 24 área: 512 mm² perímetro: 83,8 mm distancia anillo -coronaria derecha: 20 distancia anillo -coronaria izquierda: 18 unión sino tubular: 29 Ángulo para mejor proyección de trabajo: Oblicua anterior izquierda 29°, craneal 7°. aorta ascendente (a 4 cm del anillo): 30 Arco aórtico: calcificación leve - aorta descendente torácica diámetro mínimo: 22 mm aorta abdominal diámetro mínimo: 14 mm aneurisma de aorta abdominal: ausente Estenosis de arteria renal de 50%: no accesos iliofemorales: diámetro mínimo a derecha: 6.7 mm en segmento -iliaco externo - . diámetro mínimo a izquierda: 8 mm en segmento -iliaco externo - . Tortuosidad a derecha: leve - tortuosidad a izquierda: leve - calcificación a derecha: leve - Calcificación a izquierda: leve - Otros hallazgos: Cardiomegalia global severa. Calcificación de arterias coronarias. Engrosamiento de los septos interlobulillares y opacidades pulmonares parcheadas en vidrio esmerilado que probablemente representan edema intersticial. En el riñón izquierdo se aprecia una lesión exofítica redondeada, con una densidad de 52 unidades/día. Ha aumentado de volumen prostático, escasa burbujas de gas en el lumen de la vejiga.
IMPRESIÓN DIAGNÓSTICA: Accesos iliofemorales de amplitud adecuada. Lesión renal izquierda que plantea diagnóstico diferencial entre quiste con contenido denso versus nódulo sólido, requiere estudio complementario dirigido. Signos de edema pulmonar intersticial. Enfermedad ateromatosa coronaria.